Hallazgos: Árbol traqueo bronquial de calibre normal, permeable. Vasos supraaórticos de configuración habitual, aorta ascendente y descendente de calibre conservado. Defectos de llene en arteria interlobar, arterias para el lóbulo superior derecho y ambos lóbulos inferiores compatible con TEP. Arteria pulmonar aumentada de calibre, mide 3,2 cm. La relación VD/VI es de 1. No identifico linfonodos mediastínicos aumentados de volumen. En comparación con tomografía previa se observa disminución de los septos engrosados y de las imágenes en vidrio esmerilado, observándose actualmente algunos tractos fibrosos, especialmente en los lóbulos superiores hacia anterior. Se observa un área cuneiforme de relleno alveolar en lóbulo basal izquierdo que puede corresponder a un foco de infarto o hemorragia pulmonar secundaria a TEP. No observo imágenes de derrame pleural ni neumotórax. Se comparan las lesiones óseas visibles en examen previo, las que actualmente se observan de predominio esclerótico a diferencia de las anteriores, de predominio lítico, con aumento de tamaño de estas y se han hecho evidentes otras lesiones que no eran claramente visibles en estudio anterior, también escleróticas. Incidentalmente se observan lesiones focales hepáticas.
Impresión: Signos de TEP con hallazgos sugerentes de sobrecarga derecha. El foco de relleno alveolar posiblemente corresponde a infarto o hemorragia. Disminución de las imágenes de Linfangitis carcinomatosa. Implantes secundarios a nivel óseo, de aspecto esclerótico. Lesiones focales hepáticas.